INFORME DE TC DE TÓRAX

HALLAZGOS:
Aorta torácica de calibre y trayecto conservados en todos sus segmentos. No se observa flap de disección, dilataciones aneurismáticas ni signos de sangrado activo. Placa ateromatosa en el origen de la arteria carótida común izquierda, que produce estenosis luminal aproximada de un 35%. Tronco de la arteria pulmonar de 22 mm de diámetro, normal. Corazón de tamaño normal. Linfonodos mediastínicos de tamaño normal. Superficies pleurales y pericardio sin alteraciones. Árbol traqueo-bronquial principal permeable. Pulmones adecuadamente insuflados, sin imágenes de condensación ni nódulos sospechosos. Esqueleto torácico sin lesiones.

IMPRESIÓN:
Sin evidencias de patología aortica aguda. Placa ateromatosa en el origen de la arteria carótida común izquierda, no significativa.